Descripción de hallazgos: Árbol traqueo-bronquial principal permeable. Opacidades en vidrio esmerilado en ambos lóbulos superiores y lóbulo medio, de similar aspecto que en estudio previo, aunque con leve engrosamiento septal en las zonas comprometidas. Derrame pleural bilateral, con leve disminución respecto a estudio previo, que determina atelectasia parcial de ambos lóbulos inferiores. Pericardio fino, sin derrame. Corazón de tamaño normal. Grandes vasos mediastínicos de calibre y trayecto conservado. Ateromatosis cálcica en arco aórtico, aorta descendente y ramas supra aórticas. Adenopatía paracardíaca derecha de 8 mm. Catéter venoso central yugular derecho con extremo distal en vena cava superior. Espondilosis dorsal. Esqueleto torácico sin lesiones infiltrativas evidentes.